Informe de TC de tórax
Descripción de hallazgos: Tráquea y bronquios principales permeables, con secreciones en el lumen traqueal. No se observan imágenes de condensación ni nódulos sospechosos. Bandas atelectásicas en lóbulo superior izquierdo y en lóbulos inferiores. Tronco de la arteria pulmonar mide 29 mm. No se identifican defectos de llene sugerentes de trombos en este estudio no dirigido. Grandes vasos mediastínicos de calibre conservado. Calcificaciones parietales en el arco aórtico, porción descendente y en origen de los troncos supraaórticos. Corazón de tamaño conservado. Extensas calcificaciones en arterias coronarias, con puente aórtico - circunfleja y LIMA permeables. Cambios postquirúrgicos de revascularización miocárdica caracterizados por aumento de densidad de los tejidos blandos en mediastino y periaórtico. No se identifican colecciones. Leve cantidad de líquido pericárdico. No se observa derrame pleural. Se observan algunos linfonodos mediastínicos menores de 10 mm. Esternotomía y suturas metálicas continuas e indemnes. Esqueleto torácico sin lesiones infiltrativas ni destructivas evidentes.
Impresión: Cambios en mediastino post cirugía de vascularización miocárdica dentro de lo esperable. Bandas atelectásicas en LSI y en lóbulos inferiores. Resto del examen muestra cambios significativos